TC de tórax
Descripción de hallazgos: Árbol traqueo principal permeable. Ambos pulmones se encuentran bien insuflados. No se observan focos de condensación, masas ni nódulos pulmonares. No hay derrame pleural ni neumotórax. Grandes vasos mediastínicos sin alteraciones. Corazón de tamaño normal. No observo adenopatías mediastínicas ni hiliares.
Impresión: Examen sin hallazgos de significado patológico.